TC de tórax

Hallazgos:
Vía aérea principal permeable. No se observa focos de condensación. Nódulo en vidrio esmerilado en el segmento posterior del lóbulo superior derecho de 12 mm (imagen 144). Otras pequeñas densidades en vidrio esmerilado centrolobulillares en el mismo segmento. Nódulo sólido subpleural de 5 mm en el segmento apicoposterior de lóbulo superior izquierdo (imagen 78). No se observa derrame pleural. Grandes vasos mediastínicos permeables y de calibre normal. Corazón de tamaño normal. Linfonodos mediastínicos menores de 10 mm. Engrosamiento parietal concéntrico del tercio proximal del esófago, asociado a discreto aumento de densidad del tejido adiposo adyacente. Pequeñas hernias diafragmáticas posteriores con contenido adiposo. Esqueleto torácico sin lesiones infiltrativas.

Impresión:
Engrosamiento parietal del tercio superior del esófago, que puede ser de origen inflamatorio o neoplásico. Nódulo en vidrio esmerilado del lóbulo superior derecho, se sugiere controlar en 6 - 12 meses. Pequeño nódulo del lóbulo superior izquierdo de naturaleza indeterminada.